HALLAZGOS:
Examen técnicamente adecuado, con buena opacificación de la arteria pulmonar y sus ramas. No se observan defectos de llene en el árbol arterial pulmonar compatibles con trombos. Tronco de la arteria pulmonar de 33 mm de diámetro. Cámaras cardiacas de tamaño conservado, con relación VD/VI < 1. Grandes vasos mediastínicos sin alteraciones. Adenopatías mediastínicas de hasta 12 mm paratraqueales derechas, prevasculares y subcarinales. Superficies pleurales y pericardio sin alteraciones. Leve derrame pleural bilateral. Árbol traqueo-bronquial principal permeable. Pulmones sin imágenes de condensación ni nódulos. Atelectasias subsegmentarias en los segmentos apicoposterior del LSI, basales del LII, lóbulo medio y basales del LID. Esqueleto torácico sin lesiones. Hígado con signos de cirrosis. Vesícula biliar normalmente distendida con cálculos en su interior. Bazo aumentado de tamaño, mide hasta 16 mm.

IMPRESIÓN:
Examen sin evidencias de tromboembolismo pulmonar. Signos de hipertensión pulmonar. Adenopatías mediastínicas. Leve derrame pleural bilateral. Atelectasias subsegmentarias bilaterales. Signos de cirrosis hepática. Colecistolitiasis. Esplenomegalia.